TC de tórax

Hallazgos:
Árbol tráqueo-bronquial principal permeable. Pulmones bien insuflados, sin imágenes de condensación ni nódulos mayores de 3 mm. No se observa derrame pleural. Grandes vasos mediastínicos de trayecto y calibre normal. Tronco de arteria pulmonía mide 27 mm. Placas de ateroma calcificado en arco aórtico y aorta descendente. Corazón de tamaño normal. Calcificación en coronaria descendente anterior. No se observa linfonodos mediastínicos aumentados de tamaño. Se observa nódulo calcificado en mama derecha y 2 nódulos de 10 y 13 mm en la misma mama.

Impresión:
Ateromatosis calcica aortica y coronaria. Nódulos mamarios.